Descripción de hallazgos:
Árbol tráqueo bronquial principal permeable. Pulmones adecuadamente insuflados. No se observa foco de condensación. Nódulo pulmonar de 3 mm (Imagen 211) en el segmento basal antero medial del lóbulo inferior izquierdo, sin cambios respecto a examen previo. No se observan otros nódulos sospechosos. Superficies pleurales y pericárdicas sin alteraciones. Corazón de tamaño normal. Grandes vasos mediastínicos de calibre y trayecto conservado. No se observan linfonodos mediastínicos mayores de 10 mm de diámetro menor. Esqueleto torácico sin lesiones traumáticas ni destructivas evidentes.

Impresión:
Pequeño nódulo pulmonar izquierdo, sin cambios respecto a examen previo.